TC de tórax
Hallazgos: Árbol traqueobronquial principal permeable. Enfisema centrolobulillar y paraseptal bilateral moderado. Parénquima pulmonar sin imágenes de condensación. Nódulo pulmonar sólido de 6 mm en el segmento basal lateral del lóbulo inferior derecho (imagen 254). Superficies pleurales y pericardio sin alteraciones. Corazón de tamaño normal. Calcificaciones en arterias coronarias. Grandes vasos mediastínicos de trayecto y calibre normales. No se observa linfonodos mediastínicos aumentados de tamaño. Linfonodos hiliares derechos de hasta 8 mm, inespecíficos. No se aprecia lesiones óseas traumáticas ni destructivas. Imágenes focales hepáticas hipervasculares en los segmentos II y VI de hasta 13 mm.
Impresión: Nódulo pulmonar del lóbulo inferior derecho, de naturaleza indeterminada. Moderado enfisema pulmonar. Lesiones focales hepáticas, de naturaleza indeterminada, pudieran corresponder a hemangiomas.